Informe de TC de tórax

Antecedente clínico: linfoma no Hodgkin en recaída, en etapificación Tráquea y bronquios principales permeables. Estructuras vasculares mediastínicas de trayecto y calibre normales. Catéter de quimioterapia con su extremo distal en tronco venoso braquiocefálico izquierdo. No se observa linfonodos mediastínicos aumentados de tamaño. No se observan nódulos pulmonares sospechosos. Cámaras cardíacas de tamaño normal.

Impresión:
Sin evidencias de compromiso pulmonar ni mediastínico.